TC DE TÓRAX
Antecedentes clínicos: Control de nefrectomía radical izquierda asociado a metástasis costal. Resección quirúrgica de metástasis costal en febrero 2019. Se cuenta con estudio de enero de 2019 para comparar. Hallazgos Árbol traqueo-bronquial principal permeable. No se observa imágenes de condensación. Los pequeños nódulos pulmonares en el segmento superior del LII (imagen 155) y apicoposterior del LSI (imagen 75), sin cambios. Nódulo paracisural izquierdo compatible con linfonodo intrapulmonar, sin cambios. Leve derrame pleural basal derecho, y algunas calcificaciones en la superficie pleural. Corazón de tamaño normal. Calcificaciones en vasos coronarios. Grandes vasos mediastínicos de trayecto y calibre normales. Pequeñas placas calcificadas en arco aórtico. El tronco de la arteria pulmonar mide 25 mm. No se observa linfonodos mediastínicos aumentados de tamaño. Resección parcial de 8º arco costal derecho. No se observan lesiones óseas de aspecto agresivo, masa de partes blandas en la pared torácica o colecciones. Pequeña hernia de parénquima pulmonar en relación al arco costal seccionado que no sobrepasa el plano costal.
IMPRESIÓN DIAGNÓSTICA: Pequeños nódulos pulmonares izquierdos sin cambios. Leve derrame y engrosamiento pleural basal derecho. Cambios quirúrgicos de resección costal derecha. Ateromatosis aortocoronaria.